Informe de TC de tórax
Hallazgos: Vía aérea central permeable. Engrosamiento difuso de las paredes bronquiales. Foco de condensación - atelectasia periférico en el segmento medial del lóbulo medio. Nódulo sólido irregular con broncograma aéreo en segmento lateral lóbulo medio de 18 mm (imagen 177). Focos de condensación parcheados periféricos en segmento posterior del lóbulo superior derecho y en lóbulos inferiores, algunos de morfología nodular en lóbulo superior derecho, el mayor de 13 mm (123). Algunas densidades centrolobulillares en el lóbulo superior izquierdo. Patrón de atenuación en mosaico pulmonar bilateral, con áreas de atrapamiento aéreo en espiración. Vidrio esmerilado bilateral, mayor en los lóbulos inferiores. Engrosamiento septal liso y del intersticio axial bilateral. Moderado enfisema centrolobulillar. Derrame pleural de leve cuantía a derecha y laminar a izquierda. Corazón con aumento de tamaño de las aurículas. Leve derrame pericárdico. Adenopatías hiliar izquierda, paratraqueales inferiores bilaterales y paratraqueal superior izquierda de hasta 12 mm. Tronco de la arteria pulmonar de 33 mm. Resto de los grandes vasos mediastínicos de trayecto y calibre normales. Ateromatosis aórtica, de vasos supraaórticos y de arterias coronarias. Pequeñas lesiones focales hepáticas hipodensas, inespecíficas. Dilatación quística de ambas pelvis renales parcialmente visualizada, podría corresponder a quistes parapielicos o hidronefrosis.
Impresión diagnóstica: Focos de condensación bilaterales, que pueden ser de origen inflamatorio - infeccioso. Nódulos sólido en lóbulo medio de naturaleza indeterminada, indispensable controlar. Signos de edema pulmonar y signos de bronquiolitis constrictiva. Enfisema pulmonar. Dilatación de las aurículas. Derrame pleural derecho y pericárdico leves y laminar pleural izquierdo. Dilatación del tronco de la arteria pulmonar. Ateromatosis aortocoronaria y de vasos supraaórticos. Adenopatías mediastínicas.